Descripción de hallazgos: Árbol traqueo-bronquial principal permeable. Pulmones sin imágenes de condensación. Persisten sin cambios los nódulos pulmonares bilaterales, a derecha de 4 mm en el segmento basal lateral (imagen 216). A izquierda de 4 mm en el segmento anterior del lóbulo superior (imagen 100) y de 3 mm en el segmento basal posterior del lóbulo inferior (imagen 167). No es visible el nódulo de 5 mm en el segmento basal posterior de LID, tampoco aparecido nuevos nódulos sospechosos. Pequeñas áreas de retículo subpleural y densidades lineales bibasales, que no se modifican con el prono y que no estaban presentes en examen previo. No se observa panal. Superficies pleurales y pericárdica sin alteraciones. Corazón de tamaño normal. Grandes vasos mediastínicos de trayecto y calibre normales. No se observa linfonodos mediastínicos aumentados de tamaño. Esqueleto torácico sin lesiones traumáticas ni infiltrativas evidentes. Reservorio en pared torácica derecha con catéter con extremo distal insinuado en aurícula derecha.
Impresión diagnóstica: Nódulos pulmonares bilaterales descritos, sin cambios significativos. Algunos signos de enfermedad pulmonar intersticial inicial.